TC de tórax
Hallazgos: Vía aérea principal permeable. No se observa nódulos pulmonares sospechosos. Disminución del vidrio esmeriladoen el aspecto posterior del lóbulo inferior derecho. Persiste la opacidades lineales y retículo subpleural de predominio basal bilateral sin cambios significativos. No se observa derrame pleural. Grandes vasos mediastínicos permeables. Reservorio de quimioterapia subcutáneo en pared torácica anterior derecha, con extremo de catéter insinuado en aurícula derecha. Corazón de tamaño normal. No se observa derrame pericárdico. No se observan adenopatías mediastínicas, hiliares o axilares mayores a 10 mm. Sin lesiones óseas de carácter agresivo.
Impresión: Sin evidencias de diseminación torácica. Signos de enfermedad pulmonar intersticial con patrón indeterminado, sin cambios significativos.